Tomografía computada de tórax
Hallazgos: Adecuado contraste de la arteria pulmonar y sus ramas, no se observa defectos de llenado que sugieran trombos. Tronco arterial pulmonar de calibre conservado. Corazón con leve dilatación de las cavidades izquierdas. Leve derrame pericárdico. Calcificaciones en arterias coronarias. Aorta torácica de calibre normal, con algunas calcificaciones parietales. Catéter central yugular derecho con extremo distal en la unión cavoatrial y catéter central izquierdo con extremo en vena cava superior. Derrame pleural bilateral moderado, sin signos de loculación, con densidad de agua. Atelectasia parcial de los lóbulos inferiores. No se observa condensaciones. Tenues opacidades en vidrio esmerilado perihiliares y leve engrosamiento del intersticio axial. Leve acuñamiento anterior de cuerpos vertebrales dorsales inferiores. No se identificaron adenopatías.
Impresión: Sin evidencias de tromboembolismo pulmonar. Derrame pleural bilateral moderado. Algunos signos de edema pulmonar. Ateromatosis aortocoronaria. Leve derrame pericárdico.